Hallazgos: Tubo traqueal bien posicionado. Árbol traqueo bronquial principal permeable. En el parénquima pulmonar persiste un compromiso difuso caracterizado por aumento de la densidad en vidrio esmerilado asociado a áreas de relleno alveolar, septos engrosados y pequeños nódulos, alteraciones que se distribuyen preferentemente en los lóbulos inferiores y en la región central de ambos pulmonares con respeto relativo de la periferia. Respecto al control previo la alteración del parénquima pulmonar es de leve menor cuantía, si bien la diferencia puede ser secundaria a la ventilación mecánica. Moderado derrame pleural bilateral que aumenta respecto a estudio previo y determina atelectasia pasiva de segmentos basales de lóbulos inferiores. No observo masas mediastínicas. Arteria pulmonar de calibre normal. Vía venosa central izquierda con extremo distal en la cava superior. Esófago torácico con una sonda en su interior la cual tiene su extremo distal dirigido hacia el abdomen. No observo neumotórax. Llama la atención una disminución de la densidad espontánea del pool sanguíneo.
Impresión: Signos de anemia severa. Derrame pleural bilateral mayor que en estudio previo. Persistencia de compromiso parenquimatoso pulmonar que según antecedentes corresponde a hemorragia alveolar, sin variaciones significativas.